INFORME DE TC DE TÓRAX
HALLAZGOS: Sepsis de foco biliar con sospecha de siembra secundaria, Obs espondilodiscitis lumbar, cáncer de colon con metástasis hepáticas tratado. Se compara con tomografía del 20 de junio de 2019. Hallazgos. Vía aérea principal permeable. No se observa focos de condensación ni nódulos pulmonares. Bandas atelectásicas bibasales. Líquido pleural laminar a derecha. No se observa neumotórax. Grandes vasos mediastínicos permeables y de calibre normal. Persisten imágenes hipodensas en el árbol arterial pulmonar izquierdo compatible con trombos, ya descritas en examen previo. Reservorio de quimioterapia subcutáneo pectoral derecho, con extremo de catéter en vena cava superior. Corazón de tamaño normal, no se observa derrame pericárdico. Linfonodo paracardíaco derecho de 8 mm. Sin lesiones óseas de carácter agresivo en el tórax.
IMPRESIÓN: Líquido laminar pleural derecho. Pequeña adenopatía paracardíaca derecha.